Informe de TC de tórax

Hallazgos:
Árbol tráqueo-bronquial principal permeable. Grandes vasos mediastínicos de trayecto y calibre normal. Pulmones bien insuflados, focos de condensación y bandas atelectásicas subsegmentarias en ambos lóbulos inferiores. Pequeño nódulo de 3 mm en el segmento lingular inferior del LSI. No se observa derrame pleural. No se observa linfonodos mediastínicos aumentados de tamaño. Corazón de tamaño normal.

Impresión diagnóstica:
Control de tumor traqueal operado, sin signos de recidiva local ni diseminación intratorácica. Condensaciones y bandas atelectásicas bibasales. Pequeño nódulo pulmonar izquierdo de naturaleza indeterminada.